DESCRIPCIÓN DE HALLAZGOS: Examen técnicamente adecuado, con buena opacificación de la arteria pulmonar y sus ramas. Defectos de llene centrales y dilatación en el árbol arterial pulmonar compatibles con trombos de la rama interlobar izquierda, con ocupación completa de las ramas lingulares y con extensión a las ramas segmentarias y subsegmentarias del lóbulo inferior izquierdo. Otro defecto similar en rama segmentaria posterior del lóbulo superior derecho. Tronco de la arteria pulmonar de 26 mm de diámetro. Cámaras cardiacas de tamaño conservado, con relación VD/VI < 1. Aorta de calibre normal. No se observa linfonodos mediastínicos aumentados de tamaño. Árbol traqueo-bronquial principal permeable. Pequeño foco de condensación de base pleural en el segmento lingular inferior. El bronquio intermediario es pequeño, hay atresia del bronquio lobar inferior derecho y falta de desarrollo de dicho lóbulo. Atelectasias subsegmentarias bibasales. Opacidad nodular de 5 mm adyacente a la cisura mayor en el pulmón derecho y pequeño nódulo de 3 mm en la língula. Derrame pleural laminar izquierdo. Esqueleto torácico sin lesiones destructivas. Fusión parcial del quinto y sexto arco costales posteriores izquierdos.
IMPRESIÓN: Tromboembolismo pulmonar agudo bilateral sin signos de sobrecarga ventricular derecha. Foco de condensación lingular sugerente de infarto - hemorragia pulmonar. Derrame pleural laminar izquierdo. Ausencia lóbulo inferior derecho, posiblemente de origen congénito. Pequeños nódulos pulmonares bilaterales de naturaleza indeterminada.